Tomografía computada de tórax
Hallazgos: Árbol tráqueo bronquial principal permeable. Atelectasia pasiva de gran parte del lóbulo inferior izquierdo, sin variaciones significativas respecto a controles previos. Como hallazgo principal del estudio se reconoce una colección bien delimitada ubicada por detrás del estómago, y por delante del lobulo pulmonar inferior izquierdo atelectásico y la aorta, que en el control actual mide 3,8 x 1,4 x 6,5 cm, y en el estudio precedente (tomografía computada de abdomen del 21 de Septiembre) media 4,9 x 2,1 x 6,8 cm, la colección contiene líquido y algunas burbujas de gas. Presenta un trayecto con densidad de partes blandas hacia el sitio de anastomosis esófago - gástrica, sin demostrarse categóricamente una comunicación permeable entre estas dos estructuras. En el aspecto lateral derecho de la anastomosis se observan algunas burbujas de gas y cantidad laminar de líquido, las cuales han disminuido respecto a control previo. Hay un drenaje dirigido hacia esta área, que se exterioriza por el epigastrio. El esófago torácico se demuestra levemente distendido, con nivel hidroaéreo, presentando en su interior una sonda, cuyo extremo distal se dirige hacia abdomen. Derrame pleural bilateral de leve cuantía a derecha y moderado a izquierda, sin variaciones significativas respecto a control previo. Aorta torácica de arteria pulmonar de calibre normal. Corazón de tamaño normal. No hay derrame pericárdico. El resto del estudio no muestra variaciones significativas.
Impresión: Control de colección peri anastomótica esófago - gástrica, se ve de leve menor tamaño y con mejor definición de sus paredes respecto a estudio previo. Leve derrame pleural bilateral y atelectasia del lóbulo inferior izquierdo, sin variación significativa.